TC de tórax
Hallazgos: Árbol tráqueo-bronquial principal permeable, con secreciones en el lumen de la tráquea. Fenómenos de impactación mucosa de la vía aérea periférica. Grandes vasos mediastínicos de trayecto y calibre normal. Placas ateromatosas parcialmente calcificadas en troncos supraaórticos, arco aórtico y aorta descendente. Pulmones con extenso enfisema de predominio centrolobulillar bilateral. Cambios cicatriciales pleuropulmonares apicales izquierdos, con un nódulo parcialmente calcificado periférico de 11 mm. No se identifica imágenes de condensación. Nódulos sólidos bilaterales: - Nódulo sólido de 4 mm en el segmento apicoposterior del LSI (imagen 61). - Nódulo sólido de 5 mm en el segmento anterior del lóbulo superior derecho (imagen 109). - Nódulo sólido de 6 mm en el segmento apico posterior (imagen 110). Otros pequeños nódulos bilaterales que no superan los 3 mm. No se observa derrame pleural. No se observa linfonodos mediastínicos aumentados de tamaño. Linfonodos cervicales inferiores izquierdos de hasta 15 mm. Corazón de tamaño normal. Calcificaciones coronarias. Reservorio de quimioterapia pectoral derecho, con extremo distal insinuado en aurícula derecha. En ventana ósea en el sexto arco costal posterior derecho se identifica una pequeña lesión esclerótica bien definida, de aspecto no agresivo de 5 mm; se observa una imagen similar en el cuerpo vertebral de T10 de 7mm, pueden corresponder a focos de enostosis. Nódulo hipodenso tiroideo derecho de 11 mm.
Impresión: Nódulos pulmonares bilaterales, de naturaleza indeterminada. Extenso enfisema pulmonar bilateral. Linfonodos cervicales inferiores izquierdos aumentados de tamaño. Ateromatosis aortocoronaria y de troncos supraaórticos.